TC de tórax
Hallazgos: Árbol traqueo-bronquial principal permeable. Leve dilatación bronquial cilíndrica los lóbulos inferiores. No se observa imágenes de condensación ni nódulos mayores de 4 mm. Superficies pleurales y pericardio sin alteraciones. Corazón de tamaño normal. Grandes vasos mediastínicos de trayecto y calibre normales. Placas ateromatosas parcialmente calcificadas parietales en arco aórtico y aorta descendente. No se observa linfonodos mediastínicos aumentados de tamaño. Adenopatías axilares y retropectorales izquierdas, redondeadas y agrupadas, la mayor de 26 mm de eje mayor. Esqueleto torácico sin alteraciones. Nódulos hipodensos tiroideos bilaterales. Hernia hiatal por deslizamiento.
Impresión: Adenopatías axilares izquierdas. Ateromatosis cálcica aórtica. Nódulos tiroideos. Hernia hiatal.